Tomografía computada de tórax

Hallazgos:
Se obtuvo adecuada representación del territorio arterial pulmonar con el contraste endovenoso. El tronco y las ramas de la arteria pulmonar de calibre normal y permeables. Corazón de tamaño conservado, sin dilatación de ventrículo derecho. No observo adenopatías mediastínicos. Aorta torácica de calibre normal. Pulmones de volumen conservado, sin áreas de condensación, hemorragia ni nódulos sospechosos. Superficies pleurales normales. Pequeñas hernia diafragmáticas posteriores de contenido adiposo no complicadas.

Impresión:
Estudio sin evidencia de tromboembolismo pulmonar. Discreta ateromatosis de la aorta torácica.